Tomografía computada de tórax

Hallazgos:
Tráquea y bronquios principales permeables. Derrame pleural bilateral mayor a derecha, asociado a condensación y disminución de volumen en ambos lóbulos inferiores. En el resto del parénquima se observan algunos focos de ocupación del espacio aéreo mayor en las regiones superiores especialmente en el lado izquierdo. Engrosamiento septal en las regiones superiores bilateralmente. En el mediastino los grandes vasos presentan configuración y calibre normal. Ateromatosis aórtica. Corazón de tamaño conservado. No se observan linfonodos hiliares o mediastínicos aumentados de tamaño.

Impresión diagnóstica:
Derrame pleural bilateral. Condensación y disminución de volumen en ambos lóbulos inferiores asociado a focos de relleno alveolar en los lóbulos superiores. Algunos de estas condensaciones visibles pudieran corresponder a compromiso infeccioso pulmonar.